Descripción de hallazgos:
Tráquea y vía aérea central permeable. Compromiso pulmonar difuso caracterizado por áreas de panalización parcheadas. Opacidades reticulares intralobulillares, aumento de la densidad del parénquima en vidrio esmerilado y algunos lóbulos hiperlúcidos, alteraciones que se distribuyen tanto en lóbulos superiores como inferiores, y con compromiso peribroncovascular y periférico, se asocian a disminución de volumen. Con respecto al estudio previo disponible hay un incremento significativo del componente vidrio esmerilado, así como también de las opacidades reticulares en ambos campos. Aorta torácica de calibre normal con abundante calcificación del arco. Corazón de tamaño conservado. La arteria pulmonar mide 3.6 cm. Hay adenopatías mediastínicas paratraqueales, en la región aorto pulmonar, y subcarinales, que permanecen estables con respecto a estudio previo. Las imágenes del abdomen superior muestran lesiones hipodensas hepáticas y renales consistentes con quistes.

Impresión:
Enfermedad pulmonar difusa de patrón inconsistente con UIP, hay signos de progresión con respecto al estudio previo, especialmente por aumento del componente en vidrio esmerilado. El patrón es sugestivo de neumonia intersticial por hipersensibilidad.